Informe de TC de tórax

Descripción de hallazgos:
Árbol traqueo-bronquial principal permeable. Atelectasia parcial de los segmentos basal posterior y lateral del lóbulo inferior izquierdo. No se observan focos de condensación ni nódulos sospechosos. Superficies pleurales y pericardio sin alteraciones. Corazón de tamaño normal. Grandes vasos mediastínicos de trayecto y calibre normales, permeables. No se observan linfonodos mediastínicos aumentados de tamaño. Esqueleto torácico sin lesiones evidentes.

Impresión diagnóstica:
Atelectasia subsegmentaria del lóbulo inferior izquierdo.